Descripción de hallazgos: Árbol traqueo bronquial principal permeable. No se observa imágenes de condensación ni nódulos sospechosos. Banda atelectásica lingular. No se identifica derrame pleural ni pericárdico. Presencia de tejido adiposo intracisural izquierdo. Corazón de tamaño normal. Grandes vasos mediastínicos de calibre y trayecto conservados. Ateromatosis calcificada aórtica y de vasos coronarios. No se observan linfonodos mediastínicos aumentados de tamaño. Esqueleto torácico sin lesiones traumáticas ni infiltrativas.
Impresión: Examen sin evidencias de diseminación intra torácica de primario conocido. Ateromatosis calcificada aórtica y de vasos coronarios.